DESCRIPCIÓN DE HALLAZGOS:
Árbol traqueo-bronquial principal permeable. Moderada cantidad secreciones traqueales. Múltiples focos de condensación de distribución periférica y peribroncovascular, que comprometen todos los lóbulos pulmonares, con compromiso casi completo de ambos lóbulos inferiores. Escasos focos de vidrio esmerilado periféricos en los segmentos apical y ápico posterior de ambos lóbulos superiores. Superficies pleurales y pericardio sin alteraciones. Corazón de tamaño normal. Grandes vasos mediastínicos de trayecto y calibre normales. Adenopatía paratraqueal inferior izquierda de 12 mm. Esqueleto torácico sin lesiones de aspecto agresivo.

IMPRESIÓN:
Hallazgos altamente sugerentes de neumonía por COVID 19, con predominio de condensaciones. Adenopatía mediastínica.